TC de tórax

Descripción de hallazgos:
Examen limitado por artefacto de movimiento respiratorio acentaudo durante este estudio. En estas condiciones se observa tráquea y bronquios principales permeables, los pulmones poco insuflados, con presencia de foco de consolidación parcheado, comprometiendo la región central de lóbulo inferior izquierdo, además existe atelectasia pasiva en la region posterior de ambos campos pulmonares, en relación a moderado derrame bilateral y distribución homogénea. Corazón muy aumentado de tamaño, con presencia de pequeñas calcificaciones en el aparato subvalvular mitral, y anillo tricuspideo, gran dilatación de cavidades derechas, dilatación hasta 4.5 cm del tronco de la arteria pulmonar, con aorta torácica de calibre y trayectro normal, la cual presenta algunas finas calcificaciones. Escasos ganglios calcificados mediastínicos y numerosos en hilio pulmonar derecho. Las imágenes de abdomen superior muestran signos de daño hepático cronico y algunas calcificaciones en la región vesicular.

Impresión diagnóstica:
Signos de hipertensión pulmonar. Dilatación del ventrículo derecho. Derrame pleural bilateral de moderada cuantía. Pequeño de foco de consolidación del lóbulo inferior izquierdo. Signos de daño hepático crónico.